INFORME DE TC DE TÓRAX
HALLAZGOS: Árbol traqueobronquial principal permeable. Finas bandas atelectásicas basales izquierdas. No se observan imágenes de condensación ni nódulos sospechosos En el esqueleto torácico se observa angulación hacia posterior del segmento caudal del cuerpo del esternón y del apéndice xifoides, sin rotación asociada, que determina disminución del diámetro anteroposterior del tercio inferior del tórax. Índice de Haller: 4,2 medido en el sitio de mayor excavación a la altura del la novena vértebra dorsal. No se observan lesiones óseas de aspecto destructivo. Tenue desviación de la columna dorsal de convexidad derecha Corazón de tamaño normal, se posiciona adyacente a mitad inferior del cuerpo del esternón, desplazado a izquierda, siendo el surco coronario derecho la porción que lo contacta en la línea media de su superficie posterior. Grandes vasos mediastínicos de calibre y trayecto conservados. Linfonodos mediastínicos de tamaño normal.
IMPRESIÓN: Pectus excavatum con Índice de Haller de 4,2.